INFORME DE TC DE TÓRAX
DESCRIPCIÓN DE HALLAZGOS: Estudio técnicamente adecuado, lográndose una buena opacificación de la arteria pulmonar y sus ramas. No se observan defectos de llene endoluminal en el árbol arterial pulmonar sugerentes de trombos. El tronco de la arteria pulmonar mide 20 mm. Corazón de tamaño normal, con índice de relación ventrículo derecho / ventrículo izquierdo menor de 1. Resto de grandes vasos mediastínicos de calibre y trayecto normales. Calcificaciones parietales aórticas. Dos arterias bronquiales derechas, una de ellas nace de la arteria subclavia de este mismo lado. Cambios postquirúrgicos de resección de lóbulo inferior izquierdo. No se observa derrame pleural. Pericardio sin alteraciones. Arbol tráqueo bronquial principal permeable. Enfisema pulmonar de predominio centrolobulillar, mayor en lóbulos superiores. Imagen de ocupación del espacio aéreo de contornos irregulares con broncograma aéreo, en segmento superior de lóbulo inferior derecho. Engrosamiento del intersticio intralobulillar con un patrón reticular predominantemente periférico y de lóbulos inferiores, asociado a bronquiolectasias por tracción, sin un claro gradiente cráneo caudal ni zonas categóricas de panalización. Pequeña imagen nodular en segmento lateral del lóbulo medio de 6 mm. que presenta contornos poco definido rodeada por algunas opacidades en vidrio esmerilado que impresionan estar determinado por patrón reticular fino. Se identifica un segundo nódulo sólido en el segmento superior de la língula de 4 mm. (Img 74) No se observan otras lesiones nodulares de aspecto sospechoso. Adenopatías peri-esofágicas aumentados de tamaño, de hasta 8 mm. Linfonodos axilares bilaterales de hasta 7 mm. Esqueleto torácico sin lesiones óseas de aspecto agresivo. Severa disminución de espacio intervertebral T11-T12 asociado a cambios de aspecto degenerativo, sin variación respecto a estudio previo. Fracturas costales bilaterales antiguas. Esteatosis hepática.
IMPRESIÓN DIAGNÓSTICA: Estudio sin evidencias actuales de tromboembolismo pulmonar. Imagen de ocupación del espacio aéreo del segmento superior del lóbulo inferior izquierdo concordante con la sospecha de neoplasia pulmonar. Nódulos pulmonares pequeños de naturaleza indeterminada. Enfisema pulmonar asociado a leve fibrosis. Ateromatosis aórtica. Esteatosis hepática. /addendum 9-Jun-15 Addendum creado por [NOMBRE] Addendum: En la conclusión donde dice: “Imagen de ocupación del espacio aéreo del segmento superior del lóbulo inferior izquierdo concordante con la sospecha de neoplasia pulmonar”. Debe decir: “Imagen de ocupación del espacio aéreo del segmento superior del lóbulo inferior DERECHO concordante con la sospecha de neoplasia pulmonar.”